TC de tórax

Descripción de hallazgos:
Tráquea y bronquios principales permeables y de calibre normal. En el parénquima no se observan focos de condensación ni nódulos. Superficies pleurales normales. Grandes vasos de configuración y calibre conservado. Corazón de tamaño normal. No se observa linfonodos hiliares o mediastínicos aumentados de tamaño.

Impresión diagnóstica:
Examen sin hallazgos significativos.